TOMOGRAFÍA COMPUTADA DE TÓRAX

HALLAZGOS:
Árbol traqueo-bronquial principal permeable. No se observa imágenes de condensación. Pequeño nódulo pulmonar de 4 mm en el segmento anterior del lóbulo superior derecho (imagen 63). No se observa nódulos de morfología sospechosa. No se observa derrame pleural ni pericárdico. Corazón de tamaño normal. Calcificaciones a nivel del plano valvular aórtico. Distancia mínima entre el esternón y el saco pericárdico de 10 mm, a nivel de la unión esterno-xifoidea. Grandes vasos mediastínicos de calibre y trayecto normales. Placas de ateroma calcificadas aortocoronarias. En particular, se observa placas calcificadas en la unión sinotubular y arco aórtico. No se observa placas calcificadas en la aorta ascendente proximal ni distal. Linfonodos de tamaño normal, algunos calcificados mediastínicos e hiliares derechos. Fusión de los arcos costales de la primera y segunda costillas derechas. Esqueleto torácico sin lesiones traumáticas ni infiltrativas.

IMPRESIÓN DIAGNÓSTICA:
Ateromatosis calcificada aortocoronaria.